Descripción de hallazgos: Examen técnicamente adecuado, con buena representación de la arteria pulmonar y sus ramas. El tronco de la arteria pulmonar de calibre normal (28 mm) con adecuada permeabilidad de las ramas principales e intrapulmonares, sin evidencia de tromboembolismo. Corazón aumentado de tamaño, con válvulas en posición mitral, tricúspidea y aórtica, no se evidencia colecciones periprotésicas. Gran aumento de tamaño de ambas aurículas, especialmente a la izquierda, observando un pequeño defecto en la punta de la orejuela, de 9 mm, que impresiona corresponder a flujo lento, si bien no se puede descartar un pequeño trombo. Aorta torácica presenta un diámetro de 43 mm en segmento ascendente y 32 mm en segmento descendente, sin evidencias de disección, hematoma mura ni úlcera penetrante. Los troncos supraaórticos presentan un origen conjunto para arteria innominada y carótida común izquierda, el tronco innominado se presenta tortuoso y dilatado. Aorta descendente tortuosa. A nivel de mediastino se observa una imagen quística retroesternal, sin realce de las paredes, de aspecto residual (24 mm) y adyacente a ella un fragmento de alambre aislado, de aproximadamente 2 cm. Asas de alambre del esternón continuas. Pulmones adecuadamente insuflados, no observo consolidaciones. Superficies pleurales libres. Se observan fracturas parcialmente consolidadas del arco anterior de la séptima y octava costillas a izquierda.
Impresión: Examen negativo para tromboembolismo pulmonar y síndrome aórtico agudo. Cardiomegalia a expensas de gran dilatación de aurícula izquierda, con imagen de flujo lento en la punta. Dilatación de aorta ascendente, con diámetro máximo de 43 mm. Pequeña imagen líquida residual en el mediastino anterosuperior, con un fragmento de alambre aislado adyacente.